HALLAZGOS:
Árbol tráqueo-bronquial principal permeable. Tubo traqueal bien posicionado. Sonda enteral con extremo infradiafragmático. Catéter subclavio izquierdo con extremo distal en aurícula derecha. Catéter yugular derecho con extremo distal en vena cava superior. Sutura y clips quirúrgicos en língula. Dilatación de aorta ascendente, mide 41 mm. Resto grandes vasos mediastínicos de trayecto y calibre normales. Calcificaciones aortocoronarias. Corazón de tamaño conservado. Ya no se observan los focos de condensación peribroncovasculares en lóbulos superiores y disminución considerable en el lóbulo inferior derecho. Nódulos cavitados en lóbulo superior derecho, segmento medial y lateral del lóbulo medio y língula previamente con contenido denso. Disminución de tamaño del nódulo ubicado en el segmento posterior del LSD. Persisten extensas masas cavitadas en lóbulos inferiores. No se observa aparición de otros nódulos. Derrame pleural bilateral leve y atelectasias parciales basales bilaterales. Linfonodos mediastínicos aumentados de tamaño subaórtico y subcarinales, de hasta 28 mm de diámetro menor a nivel subcarinal, con centro necrótico.

IMPRESIÓN:
Disminución considerable de focos de condensación peribroncovasculares descritos en estudio previo, especialmente en lóbulos superiores. Disminución de tamaño de nódulos y masas descritas en estudio previo, las que presentan un mayor grado de cavitación. Derrame pleural leve bilateral y atelectasias parciales de lóbulos inferiores. Adenopatías mediastínicas de centro necrótico, de menor tamaño que en estudio previo. Dilatación de aorta ascendente, sin cambios.